Informe de TC de tórax
Descripción de hallazgos: Válvula aórtica bicúspide por fusión de los velos coronarianos. Gruesas calcificaciones valvulares que se extienden hacia la raíz aórtica y el tracto de salida. No se observan signos de estenosis por planimetría. Leve dilatación de la raíz aórtica a nivel de su porción sinusal, de hasta 41 mm. Resto de los segmentos de aorta torácica son de calibre y trayecto conservados. Medidas de la aorta: Segmento Medida (mm) Anillo valvular aórtico 35 Porción sinusal 41 Unión sino-tubular 38 Aorta ascendente proximal 38 Aorta ascendente distal 38 Arco aórtico transverso 35 Arco aórtico distal 30 Istmo 26 Aorta descendente 26 Aorta infradiafragmática 25 Aorta a la altura del tronco celíaco 25 Aorta a la altura de la arteria mesentérica superior 26 Tronco de la arteria pulmonar de 26 mm de diámetro. Corazón de tamaño normal. No se observan linfonodos mediastínicos aumentados de tamaño. No se identifica derrame pleural. Pericardio sin alteraciones. Árbol traqueo-bronquial principal permeable. No se observan focode condensación ni nódulos de aspecto sospechoso. Esqueleto torácico sin lesiones óseas traumáticas ni destructivas evidentes.
Impresión: Válvula aórtica bicúspide. Dilatación de la raíz aórtica de predominio a nivel de la porción sinusal.